Descripción de hallazgos:
Vía aérea principal permeable. Tubo traqueal en posición alta, a 9 cm de la carina. Foco de condensación y atelectasia que compromete todo el lóbulo inferior izquierdo. Foco de condensación y atelectasia parcial del lóbulo inferior derecho y língula. Derrame pleural izquierdo leve, con densidad de agua. No se observa neumotórax. Grandes vasos del mediastino permeables y de calibre conservado. Corazón de tamaño normal. No se observa derrame pericárdico. Tiroides aumentada de tamaño, de parénquima heterogéneo. No se observa adenopatías mediastínicas. Hernia hiatal por deslizamiento. Esqueleto torácico sin lesiones destructivas.

Impresión:
Condensación y atelectasia lobar inferior izquierda. Focos de condensación en lóbulo inferior derecho y língula. Leve derrame pleural izquierdo. Bocio. Hernia hiatal.